Hallazgos:
Árbol tráqueo bronquial principal permeable. En el parénquima pulmonar se observa un pequeño nódulo no calcificado, ubicado en el segmento anterior del lóbulo superior derecho, cercano al plano cisural menor, que mide 2 mm y no ha variado significativamente respecto a control previo. Tenue área de aumento de la densidad en vidrio esmerilado comprometiendo segmento medial del lóbulo medio, no observo áreas de panalización, tampoco se demuestran masas pulmonares. Este segmento no presentaba compromiso en TAC previo, y respecto de ese examen actualmente no se visualiza los focos de vidrio esmerilado descritos en el LSD. En el mediastino no se observa adenopatías, estructuras vasculares mediastínicas de calibre normal. Corazón de tamaño normal, no hay alteraciones pericárdica. No se demuestra derrames a nivel pleural ni pericárdico.

Impresión:
Tenue foco de aumento de la densidad en vidrio esmerilado, a nivel del lóbulo medio que podría estar en el contexto de compromiso pulmonar por su enfermedad de base. Pequeño nódulo pulmonar, estable.